Tomografía computada de tórax
Descripción de hallazgos: Tráquea y bronquios principales. Engrosamiento bronquial difuso y escasas bronquiolectasias hacia las bases. Grandes vasos mediastínicos de calibre conservado. Calcificaciones en arco aórtico, aorta descendente, troncos supraaórticos y en las arterias coronarias. No han aparecido imágenes de condensación ni nódulos pulmonares sospechosos. Patrón de atenuación en mosaico pulmonar bilateral, con menor número de estructuras vasculares en las áreas hipodensas. No se observaba elementos de fibrosis pulmonar. Superficies pleurales sin alteraciones. No se identifica derrame pleural. Corazón aumentado de tamaño. No se observa adenopatías. Esqueleto torácico visibles sin lesiones infiltrativas evidentes. Pequeña hernia hiatal por deslizamiento, sin cambios. Calcificaciones en la región mamaria derecha.
Impresión: Signos sugerentes de bronquiolitis constrictiva. Cardiomegalia. Ateromatosis aortocoronaria y de vasos supraaórticos. Pequeña hernia hiatal.